Tomografía computada de tórax

Hallazgos:
Árbol traqueo-bronquial principal permeable. Pulmones adecuadamente insuflados, sin imágenes de condensación. Mínimo derrame pleural bilateral laminar, asociado a algunas bandas atelectásicas en la base izquierda. Nódulo calcificado de 4mm en el segmento posterior del lóbulo superior derecho, de aspecto benigno. Dos nódulos menores de 5mm en el segmento superior del lóbulo inferior derecho, y uno en el segmento posterior del lóbulo superior izquierdo, de naturaleza indeterminada. Superficies pleurales y pericardio sin alteraciones. Corazón de tamaño normal. Grandes vasos mediastínicos de trayecto y calibre normales. No se observan linfonodos mediastínicos de aspecto patológico.

Impresión:
Mínimo derrame pleural bilateral laminar. Bandas atelectásicas en la base izquierda. Pequeños nódulos pulmonares de naturaleza indeterminada. Nódulo pulmonar calcificado a derecha.